TC de tórax
Descripción de hallazgos: Árbol traqueo-bronquial principal permeable, con engrosamiento bronquial difuso bilateral. Moderado enfisema paraseptal sustancial y centroacinar no confluente con algunas bullas enfisematosas de hasta 14 mm, de predominio en lóbulos superiores. No se observan imágenes de condensación ni nódulos pulmonares sospechosos. Pericardio sin alteraciones. No se observa derrame pleural. Pequeño defectos de fusión diafragmáticos posteriores bilaterales con contenido adiposo, sin signos de complicación. Corazón de tamaño normal. Grandes vasos mediastínicos de trayecto y calibre normales. Ateromatosis cálcica aórtica y en vasos supraaórticos. No se observan linfonodos mediastínicos aumentados de tamaño. Lesión sólida extrapleural de densidad grasa homogénea (-114 UH) y de contornos bien definidos, sin realce con el uso de medio de contraste y que mide 49 x 23 mm, localizada en la pared torácica posterior derecha a nivel de la séptima y octava costilla derechas. Esqueleto torácico sin lesiones de aspecto destructivo ni infiltrativo evidentes.
Impresión: Moderado enfisema pulmonar. Ateromatosis aórtica y de vasos supraaórticos Lesión de estirpe lipomatosa de la pared torácica derecha, sin características de agresividad.